TOMOGRAFÍA COMPUTADA DE TÓRAX
HALLAZGOS: Árbol traqueo - bronquial principal permeable. No se observa focos de condensación. Atelectasias subsegmentarias en la língula. Nódulos de 3 mm en los segmentos anterior y posterior del lóbulo superior derecho (imágenes 66 y 81). Nódulo de 4 mm en el segmento superior del lóbulo inferior derecho (imagen 137). Mínimo enfisema centrolobulillar de predominio en lóbulos superiores. Superficies pleurales y pericardio sin alteraciones. Corazón de tamaño normal. Grandes vasos mediastínicos de calibre y trayecto conservados. Placas de ateroma hipodensas en la aorta descendente. No se identifica linfonodos mediastínicos mayores de 10 mm. Pequeña hernia hiatal por deslizamiento. No se identifica lesiones infiltrativas en el esqueleto torácico. En la vertebra T10 se observa lesión esclerótica de aspecto no agresivo. Leve dilatación de la vía biliar extrahepática hasta 8 mm. Quiste renal izquierdo, de 66 mm, de aspecto simple.
IMPRESIÓN DIAGNÓSTICA: Pequeños nódulos pulmonares derechos, de naturaleza indeterminada. Mínimo enfisema pulmonar. Quiste renal izquierdo, Bosniak I.